Informe de TC de tórax
Descripción de hallazgos: Árbol traqueobronquial principal permeable. No se observan imágenes de condensación ni nódulos sospechosos. Nódulo de 5 mm en relación a la cisura menor, sin cambios respecto a estudio previo (imagen 159). No han aparecido nuevos nódulos. Superficies pleurales y pericardio sin alteraciones. Grandes vasos mediastínicos de calibre y trayecto normales. Corazón de tamaño normal. No se observan adenopatías mediastínicas ni hiliares. No se aprecian lesiones agresivas en esqueleto torácico. Cambios degenerativos en columna dorsal. Nódulo tiroideo izquierdo hipodenso, sin cambios. Nódulo calcificado subcutáneo de la región pectoral derecha, sin variación Reservorio de quimioterapia en región pectoral derecha, con extremo distal del catéter insinuado en aurícula derecha.
Impresión diagnóstica: Examen sin evidencia de diseminación torácica de primario conocido.